Informe de TC de tórax

Hallazgos:
Leve artefacto por movimiento cardiaco. Adecuado contrate de arteria pulmonar y ramas principales. No se observa defectos de llene sugerentes de trombos. El tronco de la arteria pulmonar mide 30 mm. Cámaras cardíacas de tamaño conservado, con relación VD/VI menor de 1. Leve derrame pericárdico. Calcificaciones en arterias coronarias. Ateromatosis cálcica aórtica y troncos supraaórticos, con mayor compromiso de arteria subclavia izquierda. Algunos linfonodos supraclaviculares, paratraqueales inferior izquierdos e hiliares levemente aumentados de tamaño, algunos de ellos calcificados. Prótesis esofágica desde su tercio distal hasta cuerpo gástrico. Árbol tráqueo-bronquial principal permeable. Leve engrosamiento de las paredes bronquiales. Fenómenos atelectásicos bibasales y pequeñas áreas de relleno alveolar basales izquierdas. Derrame pleural laminar izquierdo. Fracturas costales derechas de aspecto antiguo. Cuerpos vertebrales torácicos superiores y medios disminuidos de altura. Reservorio de quimioterapia con catéter subclavio izquierdo con extremo distal en vena cava superior. Neumoperitoneo

Impresión:
Examen sin evidencias de tromboembolismo pulmonar. Atelectasia y leve relleno alveolar basal izquierdo. Leve derrame pericárdico y derrame pleural laminar izquierdo. Ateromatosis cálcica aórtica, de troncos supraaórticos y arterias coronarias.